Informe de TC de tórax

Descripción de hallazgos:
Árbol traqueo-bronquial principal permeable. En traquea supracarinal se observa contenido hipodenso con burbujas aéreas a derecha, adherido a pared traqueal. Pulmones adecuadamente insuflados, condensación basal izquierda. Nódulo de 7 mm e imagen cavitada de 20 mm en lóbulo inferior izquierdo. Hernia diafragmática izquierda con ascenso de tejido adiposo. Nódulo de 15 mm en contenido herniario. Superficies pleurales y pericardio sin alteraciones. Corazón de tamaño normal. Grandes vasos mediastínicos de trayecto y calibre normales. No se observan linfonodos mediastínicos aumentados de tamaño. Esqueleto torácico sin lesiones.

Impresión:
Condensación basal izquierda. Nódulo sólido e imagen cavitada en lóbulo inferior izquierdo. Hernia diafragmática de contenido adiposo izquierda.